Tomografía computada de tórax

Descripción de hallazgos:
Examen técnicamente adecuado, con buena opacificación de la arteria pulmonar y sus ramas. No se observan defectos de llene en el árbol arterial pulmonar compatibles con trombos. Tronco de la arteria pulmonar de 31 mm de diámetro. Cámaras cardiacas aumentadas de tamaño, con relación VD/VI < 1. Grandes vasos mediastínicos sin alteraciones. No se observan linfonodos mediastínicos aumentados de tamaño. Aumento inespecífico del numero de linfonodos cervicales bajos. Leve derrame pleural bilateral, asociado a atelectasia pasiva de los segmentos basales de ambos lóbulos ineriores. Árbol traqueo-bronquial principal permeable. Parénquima pulmonar parcialmente evaluable por artefacto de movimiento, en estas condiciones se aprecia los pulmones adecuadamente insuflados, sin imágenes de condensación ni nódulos. Esqueleto torácico sin lesiones.

Impresión diagnóstica:
Examen sin evidencias de tromboembolismo pulmonar. Cardiomegalia, asociada a aumento del diámetro del tronco de la arteria pulmonar, hallazgos que pueden estar en contexto de una hipertensión pulmonar. Leve derrame pleural bilateral, asociada a atelectasia pasiva de los segmentos basales bilaterales.